TOMOGRAFÍA COMPUTADA DE TÓRAX
DESCRIPCIÓN DE HALLAZGOS: Se logra adecuada opacificación de la arteria pulmonar y sus ramas principales. No identifico defectos de llene sugerentes de tromboembolismo pulmonar. Corazón de tamaño normal, con adecuada relación VD / VI. Tronco de la arteria pulmonar de calibre normal, mide 28mm. Vía aérea central principal permeable. Engrosamiento bronquial difuso. No se identifican focos de condensación ni nódulos mayores de 5 mm. Pulmones parcialmente insuflados, en este contexto se aprecian tenues opacidades en vidrio esmerilado peribroncovasculares a derecha, algo más evidentes en lóbulo superior derecho y un pequeño foco en el lóbulo medio. Opacidades de aspecto atelectásico en el aspecto posterior de ambos lóbulos inferiores. Aorta torácica de calibre normal. Superficies pleurales y pericardio. No identifico adenopatías mediastínicas. Esqueleto torácico sin lesiones agresivas evidentes.
IMPRESIÓN: Estudio negativo para tromboembolismo pulmonar. Tenues opacidades en vidrio esmerilado derechas, que pudieran ser de origen inflamatorio infeccioso.